Tomografía computada de tórax

Hallazgos:
Árbol tráqueo-bronquial principal permeable. Grandes vasos mediastínicos de trayecto y calibre normal. Imágenes de enfisema centroacinar comprometiendo fundamentalmente los lóbulos superiores. Tres nódulos de 2 mm de diámetro en el segmento apicoposterior del lobulo superior izquierdo. Nódulo de 2 mm de diámetro en el segmento posterior del lobulo superior derecho. Dos nódulos de 2 mm de diámetro en el lobulo medio. Nódulo de 2 mm de diámetro en el segmento superior del lobulo inferior izquierdo. Nódulo de 3 mm de diámetro en el segmento basal antero medial del lobulo inferior izquierdo. Densidades lineales de aspecto residual en el lobulo medio y segmento anterior del lobulo superior derecho, donde se observa algunas bronquiectasias cilíndricas. No se observa derrame pleural. No se observa linfonodos mediastínicos aumentados de tamaño. Corazón de tamaño normal. No se observa linfonodos mediastínicos aumentados de tamaño.

Impresión diagnóstica:
Enfisema pulmonar. Bronquiectasias cilíndricas en lobulo medio y segmento anterior del lobulo superior derecha. Pequeños nódulos pulmonares bilaterales de naturaleza indeterminada.